Tomografía computada de tórax
Descripción de hallazgos: Vía aérea principal permeable. Leve progresión del compromiso pulmonar difuso caracterizado por panalización y patrón reticular bilateral de distribución predominantemente periférica y basal, asociado a algunas bronquiectasias y bronquiolectasias por tracción, y opacidades parchadas en vidrio esmerilado de ambas bases. Nódulo sólido del segmento basal posterior derecho de leve derecho menor tamaño que en estudio previo, actualmente mide 6 mm (imagen 218). Nódulo sólido pericisural del lóbulo inferior izquierdo, compatible con linfonodo intrapulmonar, sin cambios. No se observa derrame pleural ni neumotórax. Corazón de tamaño normal. Calcificaciones de las arterias coronarias. Stents metálicos en el territorio de la arteria coronaria izquierda. No se observa derrame pericárdico. Arteria pulmonar dilatada, mide 33 mm. Aorta de calibre normal, con algunas calcificaciones parietales a nivel del arco y D de su porción descendente. Origen común de la arteria carotídea izquierda y del tronco braquiocefálico derecho, como variante anatómica. No se observan linfonodos mayores de 10 mm. Esqueleto tóracico sin lesiones traumáticas ni destructivas.
Impresión diagnóstica: Leve progresión de enfermedad pulmonar difusa, con patrón UIP. Leve disminución de tamaño del nódulo sólido basal posterior derecho. Leve dilatación de la arteria pulmonar. Ateromatosis aortocoronaria.